Informe de TC de tórax

Hallazgos:
Árbol traqueo-bronquial principal permeable. Pulmones adecuadamente insuflados. Opacidades pulmonares bilaterales en vidrio esmerilado asociado a retículo y escasa consolidación, de distribución periférica y peribroncovascular, en todos los lóbulos pulmonares. Bandas subpleurales bilaterales. Superficies pleurales y pericardio sin alteraciones. Corazón de tamaño normal. Grandes vasos mediastínicos de trayecto y calibre normales. Ateromatosis aórtica, coronaria y en troncos supra-aórticos. Adenopatía paratraqueal derecha de 11 mm de diámetro. No se observan otros linfonodos mediastínicos aumentados de tamaño. Esqueleto torácico sin lesiones agresivas o traumáticas recientes. Hígado con aumento de planos cisurales, bordes romos. Clips quirúrgicos en lecho vesicular. Riñones con signos de enfermedad poliquística. Bazo aumentado de tamaño.

Impresión diagnóstica:
Neumonía multifocal con escasos elementos de organización, en patrón típico de COVID-19. Ateromatosis aórtica, coronaria y en troncos supra-aórticos. Signos de daño hepático crónico. Esplenomegalia. Enfermedad poliquística autosómica dominante del adulto.